TC de tórax

Hallazgos:
Árbol traqueo-bronquial principal permeable. Opacidades nodulares centrolobulillares mal definidas en vidrio esmerilado apicales bilaterales. Nódulo en vidrio esmerilado de 8 mm en el segmento basal lateral del LII (imagen 83) y nódulo sólido de 5 mm en el segmento basal anterior del LID (imagen 72). Superficies pleurales y pericardio sin alteraciones. Corazón de tamaño normal. Grandes vasos mediastínicos de trayecto y calibre normales. Leve ateromatosis aórtica. No se observan linfonodos mediastínicos aumentados de tamaño. Esqueleto torácico sin lesiones traumáticas ni infiltrativas evidentes. Bocio difuso

Impresión:
Nódulos pulmonares en ambos lóbulos inferiores, de aspecto indeterminado, uno de ellos en vidrio esmerilado. Se sugiere control. Bocio difuso. Leve ateromatosis aórtica.